Hallazgos:
Persisten los signos de un compromiso intersticial bilateral con cambios fibrosos en el pulmón derecho sin variaciones. Ha disminuido el engrosamiento septal en el lóbulo superior izquierdo al comparar con estudio previo. No se observa derrame pleural. Focos de menor densidad en el parénquima pulmonar puede corresponder a fenómenos de redistribución vascular. Grandes vasos de calibre conservado. El corazón ha disminuido de tamaño al comparar con estudio anterior. Linfonodos hiliares y mediastínicos sin variaciones.

Impresión diagnóstica:
Disminución del engrosamiento septal visualizado en el pulmón izquierdo en estudio previo y disminución de tamaño del corazón, lo que es compatible con resolución de un edema pulmonar. Signos de enfermedad pulmonar intersticial fibrosa mayor a derecha.